HALLAZGOS:
Árbol tráqueo-bronquial principal permeable. Pulmones bien insuflados, sin imágenes de condensación. Persiste pequeño nódulo sólido de 2 mm en el segmento anterior del lóbulo superior derecho (imagen 57) No se observa derrame pleural. Linfonodos prevasculares, paratraqueales, subcarinales, hiliar derecho, mamario interno derecho, paracardiacos, supraclaviculares bilaterales y paraesofágicos de tamaño aumentado que llega a 21 mm en el eje mayor, algunos presentan un mayor diámetro que en examen previo. Corazón de tamaño normal. Derrame pericárdico de leve cuantía sin cambios. Grandes vasos mediastínicos de trayecto y calibre normal. Placas de ateroma con algunas calcificaciones en aorta, troncos arteriales supraaórticos y en arterias coronarias. Hernia hiatal por deslizamiento. Lesión esclerótica del cuerpo de T11 con aspecto de implante secundario, sin cambios. Reservorio de quimioterapia en la pared torácica izquierda con catéter venoso continuo, cuyo extremo llega a la vena cava superior.

IMPRESIÓN DIAGNÓSTICA:
Adenopatías mediastínicas, hiliar derecha, mamaria interna derecha, supraclaviculares bilaterales y paraesofégicas, algunas de mayor tamaño que en examen previo. Pequeño nódulo pulmonar sólido de naturaleza indeterminada del lóbulo superior derecho, sin cambio de tamaño. Derrame pericárdico de leve cuantía. Lesión vertebral nivel T 11 con aspecto de implante secundario, sin cambios. Ateromatosis aórtica, de trocos arteriales supraaórticos y arterias coronarias. Hernia hiatal por deslizamiento.